Hallazgos:
Examen limitado por hipoinsuflación y artefacto de movimiento respiratorio. Vía aérea central principal permeable. No se identifican imágenes de condensación ni nódulos pulmonares mayores de 6 mm en parénquima expandido. Pequeño nódulo de 3 mm apical derecho (imagen 81), indeterminado. Moderado derrame pleural izquierdo, con atelectasia casi completa del lóbulo inferior izquierdo, persistiendo algunas áreas expandidas de los segmentos superior y basal posterior insuflados. Pericardio sin alteraciones. Aumento de tamaño de cavidades izquierdas. Extensas calcificaciones en vasos coronarios y del anillo mitral. Dilatación del tronco la arteria pulmonar hasta 37 mm. Aorta torácica de calibre conservado, con numerosas placas ateromatosas parcialmente calcificadas en el arco y aorta torácica descendente. Elongación de los vasos supraaórticos, con placas ateromatosas calcificadas. No se identifican adenopatías mediastínicas. Pequeña lesión esclerótica de 6 mm en la apófisis transversa izquierda de T8. Varices esofágicas.

Impresión:
Moderado derrame pleural izquierdo, con atelectasia parcial lobar inferior izquierda. Dilatación del tronco la arteria pulmonar. Dilatación de cavidades cardíacas izquierdas. Ateromatosis aortocoronaria y de vasos supraaórticos. Lesión esclerótica en apófisis transversa izquierda de T8, indeterminada.